Informe de TC de tórax

Hallazgos:
Examen técnicamente adecuado, con buena opacificación de la arteria pulmonar y sus ramas. No se observa defectos de llene en el árbol arterial pulmonar compatibles con trombos. Tronco de la arteria pulmonar de 24 mm de diámetro. Cámaras cardiacas de tamaño conservado, con relación VD/VI < 1. Grandes vasos mediastínicos sin alteraciones. Placas ateromatosas calcificadas aórticas y vasos supraaórticos. No se observa linfonodos mediastínicos aumentados de tamaño. Árbol traqueo-bronquial principal permeable. Engrosamientos pleurales apicales bilaterales. Pulmones sin imágenes nódulos sospechosos. Opacidades nodulares en vidrio esmerilado, algunas de ellas confluentes en el lóbulo inferior derecho. La línea derrame pleural laminar derecho. Esqueleto torácico sin lesiones.

Impresión diagnóstica:
Examen sin evidencias de tromboembolismo pulmonar. Opacidades en vidrio esmerilado en el lóbulo inferior derecho, de aspecto inflamatorio-infeccioso. Ateromatosis aortica y de vasos supraaórticos.